TOMOGRAFÍA COMPUTADA DE TÓRAX

HALLAZGOS:
Árbol traqueo-bronquial principal permeable. La pared costal izquierda muestra cambios postquirúrgicos con ausencia de los músculos pectorales y glándula mamaria. Las costillas 2, 3, 4, 5 y 6 izquierdas anteriores presentan fenómenos osteoblásticos, formando masas exofíticas en el 2° y 3er arco costal, de hasta 23 x 23 x 31 mm, asociado a fracturas antiguas no consolidadas. Engrosamiento de las partes blandas extrapulmonares en el segundo espacio intercostal izquierdo anterior, que impresiona corresponder a músculos intercostales. Condensación parenquimatosa de base pleural en segmento lingular del LSI, asociado a disminución de volumen, con fenómenos retráctiles, bronquiectasias y bronquiolectasias por tracción en la lingula y segmento anteromedial del LII. Patrón en mosaico difuso bilateral, que se acentúa en espiración. No se observa nódulos mayores de 4 mm. Leve derrame pleural izquierdo. Corazón de tamaño normal. Calcificaciones coronarias. Leve derrame pericárdico. Aorta y arteria pulmonar de calibre normal. Calcificaciones parietales aorticas y de vasos supra-aórticos. Linfonodos mediastínicos subcarinales de hasta 14 mm. Adenopatía cervical inferior derecha de 11 mm. Tiroides parcialmente visible, con nódulos derechos.

IMPRESIÓN:
Los hallazgos descritos en pared torácica y pulmón izquierdo son de aspecto secuelar postquirúrgico asociado a estigmas post-actínicos. En particular, no se puede descartar degeneración maligna. De estimarse necesario, puede complementarse con RM de pared torácica. Adenopatías mediastínica y cervical inferior derecha, inespecíficas. Leve derrame pleural izquierdo. Leve derrame pericárdico. Signos de atrapamiento aéreo sin otras alteraciones asociadas, lo que sugiere una bronquioitis constrictiva. Ateromatosis aorto-coronaria y de vasos supra-aórticos.